INFORME DE TC DE TÓRAX
HALLAZGOS: Traquea y vía aérea principal permeable. Enfisema centrolobulillar y paraseptal moderado a severo, con bulas de hasta 7,5 cm a derecha y hasta 6,6 cm a izquierda. No se visualizan focos de condensación. Nódulo pulmonar de 3 mm adosado a la pleura en el segmento lateral del lóbulo medio. Nódulo de 4 mm periferico en el segmento anterior del lóbulo inferior derecho. Nodulo de 2 y 3 mm basales anteriores izquierdos, subpeurales del LII. Nodulo de 3 mm subpeural apicoposterior del LSI. No se observa derrame pleural o neumotórax. Corazón de tamaño normal. Calcificaciones coronarias izquierdas. No se identifica derrame pericardico. Grandes vasos mediastínicos de calibre y trayecto normal, con algunas placas ateromatosas aórticas y coronarias calcificadas.
IMPRESIÓN DIAGNÓSTICA: Extenso enfisema pulmonar con bulas bilaterales. Nódulos pulmonares bilaterales de naturaleza indeterminada.